TC de tórax
Hallazgos: Árbol tráqueo-bronquial principal permeable. Grandes vasos mediastínicos de trayecto normal. Aorta ascendente de hasta 43 mm de diámetro. Aorta descendente de 22 mm. No se observa imagen de disección o hematoma intramural. Tronco de la arteria pulmonar de 25 mm. Calcificaciones en el plano valvular aórtico. Pulmones bien insuflados, sin imágenes de condensación ni nódulos. No se observa derrame pleural. No se observa linfonodos mediastínicos aumentados de tamaño. Corazón de tamaño normal. Esqueleto torácico sin alteraciones.
Impresión: Leve dilatación de aorta ascendente.